INFORME DE TC DE TÓRAX
HALLAZGOS: Raíz aórtica de morfología tricúpide, origen habitual de las arterias coronarias, las cuales presentan calcificaciones, siendo permeables en segmentos proximales. Las medidas de la raíz aórtica son: Anillo: 27 Senos de Valsalva: 41 Unión sinotubular: 41 Aorta ascendente: 47 x 45 (a nivel de la AP) Arco aórtico de ramificación convencional, tronco supra aórticos permeables, arterias subclavias permeables. Aorta descendente de calibre normal. La aorta ascendente no presenta calcificaciones. El arco aórtico presenta calcificación leve al igual que la aorta descendente, no hay placas de superficies irregular ni móviles en la aorta torácica. Corazón aumentado de tamaño. Dilatación aneurismática localizada infero apical del VI, de aproximadamente 3 cm. Velos valvulares aórticos y mitrales no calcificados, finos. Las imágenes de abdomen superior muestran una lesión quística parcialmente calcificada del bazo, y un nódulo de densidad adiposa en la glándula supra renal derecha.
IMPRESIÓN: Dilatación de la aorta ascendente. Ateromatosis coronaria. Mínimo ateroma del arco aórtico. Aneurisma infero apical del ventrículo izquierdo. Quiste esplénico, de naturaleza indetermina.